Hallazgos: Examen técnicamente adecuado, con buena opacificación de la arteria pulmonar y sus ramas. Defecto de llene hipodenso central en rama pulmonar derecha, rama lobar y segmentaria para el lóbulo superior derecho compatibles con trombos. Defectos de llene centrales segmentarios hacia la língula y del lóbulo inferior izquierdo. Tronco de la arteria pulmonar de 25 mm de diámetro. Ventrículos de tamaño conservado, con relación VD/VI < 1. Dilatación biauricular. Grandes vasos mediastínicos de trayecto y calibre normales. Ateromatosis cálcica del arco aórtico y aorta descendente. Adenopatías mediastínicas subaórticas y subcarinales de hasta 11 mm. Algunos linfonodos mediastínicos calcificados. Derrame pleural bilateral, laminar. No se observa derrame pericárdico. Árbol traqueo-bronquial principal permeable. Masa de 37 mm de diámetro en el lóbulo superior izquierdo, provocando retracción de la superficie pleural. Nodulos centrolobulillares y pequeños focos de condensación lobulillar en ambos pulmones. Engrosamiento septal liso bilateral. Esqueleto torácico sin lesiones. Imagen sugerente de lipoma en la pared torácica derecha, bajo el músculo dorsal ancho.
Impresión: Signos de tromboembolismo pulmonar agudo en rama pulmonar derecha y segmentarios bilaterales, sin signos de sobrecarga del VD. Masa del LSI con retracción pleural. Como primera posibilidad considerar lesión neoplásica. Engrosamiento septal liso bilateral. El diagnóstico diferencial incluye edema cardiogénico vs linfangitis carcinomatosa. Derrame pleural bilateral, laminar. Adenopatías mediastínicas. Ateromatosis aórtica.